TC de tórax
Descripción de hallazgos: Examen técnicamente adecuado con buena opacificación de la arteria pulmonar y sus ramas. No se observa defectos de llene sugerentes de trombos. Tronco de la arteria pulmonar mide 27 mm. Grandes vasos mediastínicos de trayecto y calibre normal. Placas de ateroma calcificadas en aorta y origen de subclavia izquierda. Cámaras cardíacas de tamaño conservado, con relación VD/VI < a 1. No se observa derrame pericárdico. Calcificaciones coronarias. Pequeña hernia hiatal. Pequeños vasos tortuosos periesofágicos en tercio distal y linfonodos prominentes de hasta 7 mm. Adenopatías subcarnales e hiliares bilaterales de hasta 12 mm. Vía aérea central permeable. Cambios postquirúrgicos de lobectomía media. Han aumentado de tamaño los nódulos sólidos del segmento apicoposterior del LSI mide actualmente 9 mm (imagen 158) (previo 7 mm), del segmento anterior del LSI mide actualmente 9 mm (imagen 188) (previo 6 mm) y del segmento basal posterior del LID (imagen 297) de 7 mm actual (previo 5 mm). Otros de menor tamaño no muestran variaciones significativas. Han aparecido extensas opacidades en vidrio esmerilado parcheadas de distribución predominantemente periférica que comprometen todos los lóbulos pulmonares, en mayor magnitud los inferiores. En algunas áreas se asocia a engrosamiento septal dando aspecto de empedrado. Atelectasias subsegmetarias bibasales y lingular inferior. No se observa lesiones óseas destructivas. Cambios degenerativos multisegmentarios de la columna cérvico-dorsal.
Impresión: Sin evidencia de tromboembolismo pulmonar. Hallazgos pulmonares altamente sugerentes de neumonía por COVID-19. Progresión en el tamaño de las metástasis pulmonares. Adenopatías hiliares y mediastínicas. Ateromatosis aortocoronaria y de troncos supraaórticos.